Tomografía computada de tórax
Descripción de hallazgos: Árbol traqueo-bronquial principal permeable, con tubo endotraqueal en su interior a aproximadamente 31 mm de la carina. Pulmones adecuadamente insuflados, sin imágenes de condensación ni nódulos pulmonares mayores 5 mm de diámetro. Signos de bronquilitis en el lóbulo superior izquierdo. Leve retículo subpleural bilateral en ambas bases pulmonares y en segmentos lateral del lóbulo medio y segmento inferior de la língula. Moderado enfisema bilateral centrolobulillar de predominio en ambos lóbulos superiores. Quiste pulmonar de 20 mm de diámetro en segmento basal posterior del lóbulo inferior derecho. No se identifica derrame pleura ni pericárdico. Corazón de tamaño normal. Ateromatosis aórtico y coronaria calcificada. Grandes vasos mediastínicos de trayecto y calibre normales. Tronco de la arteria pulmonar mide 25 mm de diámetro. No se observan linfonodos mediastínicos aumentados de tamaño. Esqueleto torácico sin lesiones traumáticas ni destructivas evidentes. En las porciones visibles del abdomen destaca hígado con cambios morfológicos de cirrosis.
Impresión diagnóstica: Leve retículo subpleural bilateral de predominio en ambas bases pulmonares sugerente a enfermedad pulmonar intersticial difusa. Signos de bronquilitis en el lóbulo superior izquierdo. Moderado enfisema centrolobulillar bilateral. Ateromatosis aórtico y coronaria. Cirrosis hepática.